Tomografía computada de tórax

Descripción de hallazgos:
Vía aérea principal permeable. Menor volumen pulmonar derecho. No se observa focos de condensación. Moderado a severo enfisema centrolobulillar y paraseptal bilateral. Opacidad nodular de 4 mm en el segmento posterior del lóbulo superior derecho. Algunos pequeños nódulos pulmonares menores de 5 mm bilaterales calcificados. No se observa derrame pleural. Grandes vasos del mediastino de trayecto y calibre conservados, con placas de ateromas parcialmente calcificadas parietales aórticas y en troncos supraaórticos. Corazón de tamaño conservado. Engrosamiento parietal asimétrico del tercio medio del esófago, de bordes irregulares, asociado a dilatación proximal, con contenido de retención, leve aumento de densidad del tejido adiposo circundante y algunos linfonodos regionales de hasta 9 mm. Linfonodos cervicales inferiores derechos, mediastínicos prevasculares, paratraqueales superiores e inferiores derechos, subaórticos y periesofágicos aumentados de tamaño hasta 17 mm a nivel paratraqueal inferior derecho. Linfonodo subcarinal de tamaño normal, con calcificaciones. Tiroides aumentada de tamaño, con nódulos bilaterales, algunos parcialmente calcificados. Lesión osteolítica con componente de partes blandas de aproximadamente 36 mm en el 8vo arco costal anterior derecho. Aplastamiento de cuerpo vertebral T11.

Impresión:
Engrosamiento parietal del esófago medio de aspecto neoplásico asociado a adenopatías regionales, mediastínicas y cervicales inferiores derechas, concordante con diagnóstico de referencia. Lesión osteolítica costal derecha con componente de partes blandas, compatible con implante secundario. Enfisema pulmonar. Ateromatosis aórtica y de troncos supraaórticos. Nódulos tiroideos. Aplastamiento vertebral dorsal inferior.